Informe de TC de tórax
Hallazgos: Examen parcialmente limitado por artefactos de movimiento respiratorio y condiciones clínicas del paciente. Dudoso defecto de llene para la arteria segmentaria medial del lóbulo medio y defecto central de las arterias subsegmentarias del segmento basal posterior derecho, en las condiciones del examen pueden corresponder a imágenes artefactuales por movimiento o trombos. Tronco de la arteria pulmonar de 25 mm de diámetro. Cámaras cardiacas de tamaño conservado, con relación VD/VI < 1. Grandes vasos mediastínicos de trayecto y calibre conservados. Ateromatosis mixta del cayado aórtico. Linfonodos hiliarea aumentados de tamaño. No se observa derrame pleural. Árbol traqueo-bronquial principal permeable. Condensación - atelectasia parcial pasiva de lóbulo inferior izquierdo. Hipodensidades sugerentes de enfisema. Ascenso del cuerpo y fondo gástrico hacia el tórax.
Impresión: Examen técnicamente limitado que no permite caracterizar adecuadamente el árbol arterial, en estas condiciones se observa dudoso defecto de llene para la arteria segmentaria medial del lóbulo medio y defecto central de las arterias subsegmentarias del segmento basal posterior derecho, en las condiciones del examen pueden corresponder a imágenes artefactuales por movimiento o trombos. Correlacionar con clínica, laboratorio y controlar. Focos de condensación -atelectasia, en el lóbulo inferior izquierdo. Ateromatosis aórtica.